TC de tórax
Hallazgos: Examen técnicamente adecuado, con buena opacificación de la arteria pulmonar y sus ramas. Se identifican defectos de llene endoluminales compatibles con trombos en rama principal derecha con compromiso de las ramas subsegmentarias anterior y posterior del LSD, medial y lateral del LM y segmentarias basales del LID y izquierda se identifican trombos en las ramas subsegmentarias lingulares del LSI y segmentarias basales del LII. Tronco de la arteria pulmonar de 24 mm de diámetro. Relación VD/VI < 1. Ambos valores en rango normal. Grandes vasos mediastínicos sin alteraciones. Linfonodos mediastínicos de tamaño normal. Corazón de tamaño normal. Superficies pleurales y pericardio sin alteraciones. Árbol traqueo-bronquial principal permeable. Pulmones adecuadamente insuflados, sin imágenes de condensación ni nódulos. Esqueleto torácico sin lesiones.
Impresión: Signos de tromboembolismo pulmonar masivo con compromiso de la rama principal derecha y ramas subsegmentarias, según lo descrito.